TC de tórax
Hallazgos: Árbol traqueo bronquial principal permeable. Elevación del hemidiafragma derecho. Pulmones adecuadamente insuflados, con atelectasias lineales bibasales de predominio derecho, sin imágenes de condensación. Nódulos calcificados de 4.5 mm en segmento lateral del lóbulo medio (imagen 175) y de 2 mm calcificado en segmento superior del lóbulo inferior izquierdo (imagen 153), benignos. No se observa nódulos sospechosos. Leve derrame pleural bilateral. Superficie pleural lisa. Pericardio sin alteraciones. Corazón de tamaño normal. Grandes vasos mediastínicos de calibre y trayecto normales. No se observa linfonodos mediastínicos aumentados de tamaño. No se observa lesiones óseas de aspecto agresivo. Aumento de tamaño de glándulas mamarias, posiblemente en contexto de DHC. Signos de daño hepático crónico, ascitis y lesión focal hepática hipervascular sin cambios significativos.
Impresión: Leve derrame pleural bilateral.